ANTECEDENTES: Caída altura desde camioneta. Compromiso de conciencia transitorio y otorragia izquierda. HALLZGOS: Vía aérea principal permeable. No se observa focos de condensación ni nódulos sospechosos. No se identifica derrame pleural ni pericárdico. Corazón de tamaño normal. Grandes vasos mediastínicos permeables, de calibre conservado. No se identifican linfonodos mediastínicos mayores de 10 mm. No identifico lesiones oseas evidentes
Impresión diagnóstica: Examen sin hallazgos significativos.